TC de tórax

Hallazgos:
Tráquea y bronquios principales permeables y de calibre conservado. Enfisema pulmonar centrolobulillar y paraseptal. En relación a la cisura menor se observa una bula de 3.5 cm de diámetro. Granulomas calcificados bilaterales. No se observan focos de condensación ni derrame pleural. Grandes vasos de configuración y calibre normal. Ateromatosis aórtica. En el mediastino pre-vascular, adyacente a la arteria subclavia y carótida izquierda se observan dos adenopatías que miden 1.7 y 2.4 cm de diámetro. Corazón de tamaño normal. Ateromatosis de arterias coronarias. Hernia hiatal por deslizamiento. Glándulas suprarrenales normas., Nódulo tiroídeo izquierdo hipodenso de 10 mm aproximadamente.

Impresión:
Enfisema pulmonar. Adenopatías mediastínicas que pueden ser metastásicas. Ateromatosis aórtica y de arterias coronarias. Nódulo tiroídeo izquierdo. Hernia hiatal.